Informe de TC de tórax
Hallazgos: Árbol traqueo-bronquial principal permeable. Sin imágenes de condensación. Nódulo pulmonar sólido de bordes espiculados y con imágenes quísticas y de broncograma aéreo en su interior, ubicado en el segmento posterior del lóbulo superior derecho adyacente a la cisura mayor, mide 26 x 23 x 20 mm en sus ejes mayores. Provoca leve retracción pleural y no presenta calcificaciones en su espesor. Imagen nodular en la cisura menor, que impresiona corresponder a linfonodo. Atelectasia subsegmentaria basal derecha. Superficie pericárdica sin alteraciones. Corazón de tamaño normal. Grandes vasos mediastínicos de trayecto y calibre normales. Adenopatías paratraqueal superior derechas y subcarinal de hasta 15 mm. Pequeña lesión lítica en aspecto lateral de la sexta costilla derecha. Nódulo tiroideo izquierdo hipodenso con calcificación en su interior. Pequeño nódulo cutáneo dorsal izquierdo.
Impresión: Nódulo pulmonar derecho de aspecto neoplásico, puede corresponder a un primario pulmonar. Adenopatías mediastínicas. Nódulo tiroideo izquierdo. Pequeña lesión lítica costal derecha.